INFORME DE TC DE TÓRAX

HALLAZGOS:
Vía aérea principal permeable. Significativa disminución de tamaño del foco de condensación del lóbulo superior izquierdo, persistiendo un área de relleno alveolar peribroncovascular asociada a bronquiectasias por tracción y fenómenos atelectásicos en dicho lóbulo. Tenues opacidades nodulares en vidrio esmerilado peribroncovasculares de predominio central en el pulmón derecho, ya visibles en exámenes previos, sin cambios. No han aparecido nódulos ni imágenes cavitadas. Imagen quística de 7 mm en el segmento apical del lóbulo superior derecho, sin variaciones. No se observa derrame pleural ni neumotórax. Grandes vasos mediastínicos de calibre conservado, con placas de ateroma parietales aórticas y en troncos supraaórticos parcialmente calcificadas. Corazón de tamaño normal. Extensas calcificaciones en arterias coronarias. Linfonodos mediastínicos de tamaño normal. Catéter subclavio derecho con extremo en vena cava superior. Pequeña hernia hiatal por deslizamiento.

IMPRESIÓN DIAGNÓSTICA:
Foco de condensación del lóbulo superior izquierdo de significativo menor tamaño que en examen previo. Ateromatosis cálcica aórtica, de troncos supraaórticos y de arterias coronarias.